INFORME DE TC DE TÓRAX
HALLAZGOS: Árbol traqueobronquial principal permeable. Nódulo de atenuación en vidrio esmerilado de 6 mm en el segmento anterior del lóbulo superior derecho (imagen 132). Superficies pleurales y pericardio sin alteraciones. Corazón de tamaño normal. Grandes vasos mediastínicos de calibre y trayecto normales, permeables. No se observan linfonodos mediastínicos aumentados de tamaño. Esqueleto torácico sin lesiones infiltrativas evidentes. Defecto central de 5 mm de aspecto no agresivo en el cuerpo del esternón.
IMPRESIÓN: Nódulo de atenuación en vidrio esmerilado en lóbulo superior derecho, podría ser de origen inflamatorio, se sugiere control con tomografía computada en tres meses.